TC DE TÓRAX

DESCRIPCIÓN DE HALLAZGOS:
Examen técnicamente adecuado, con buena opacificación de la arteria pulmonar y sus ramas. No se observan defectos de llene en el árbol arterial pulmonar compatibles con trombos. Tronco de la arteria pulmonar de 23 mm de diámetro. Relación VD/VI < 1. Cardiomegalia. Grandes vasos mediastínicos sin alteraciones. No se observan linfonodos mediastínicos aumentados de tamaño. Pericardio sin alteraciones. Derrame pleural bilateral, asociado a focos de condensación atelectásicos. Bandas atelectásicas basales y apical izquierda Árbol traqueo-bronquial principal permeable. Pulmones adecuadamente insuflados. Nódulos sólidos de 4 mm en el segmento apical del LSD, 3 mm en el segmento posterior del LSD, de 5 y 3 mm en segmento medial del lóbulo medio, de 3 mm en el segmento apical del LID, de 3 mm en el segmento apical del LSI. Imagen compatible con hemangioma vertebral e T11.

IMPRESIÓN DIAGNÓSTICA:
Examen sin evidencias de tromboembolismo pulmonar. Condensación con componente atelectasico del lobulo superior izquierdo que se sugiere controlar. Derrame pleural bilateral. Cardiomegalia. Atelectasias subsegmentarias. Nódulos pulmonares de naturaleza indeterminada.